DESCRIPCIÓN DE HALLAZGOS:
Árbol traqueo bronquial principal permeable. Parénquima pulmonar sin imágenes de condensación ni nódulos sospechosos. Corazón de tamaño normal. No se observa derrame pericárdico. Grandes vasos mediastínicos son de trayecto y calibre normales. No se observan linfonodos mediastínicos aumentados de tamaño. No se observa derrame pleural. Esqueleto torácico sin evidencias de lesiones destructivas. Signos de daño hepático crónico, asociado a hipertensión portal, caracterizada por circulación venosa colateral y várices esofagogástricas. Lesiones hipodensas hepáticas bien definidas, la mayor de 87 mm y lesión hipodensa poco delimitada de 20 mm en el segmento VII. Pequeños cálculos calcificados en la vesícula biliar.

IMPRESIÓN:
Examen sin evidencia de diseminación intratorácica. Lesiones hipodensas hepáticas de naturaleza indeterminada. Signos de daño hepático crónico asociado a hipertensión portal. Colelitiasis.